INFORME DE TC DE TÓRAX

HALLAZGOS:
Tráquea y bronquios principales permeables. En el parénquima pulmonar no observo focos de condensación. Existe un nódulo no calcificado de 4.4 mm en segmento lateral del lóbulo inferior derecho. No observo otros nódulos pulmonares. No observo derrame pleural. En el mediastino no se demostró adenopatías. Aorta y arteria pulmonar de calibre normal. Corazón de tamaño normal, no hay alteraciones pericárdicas.

IMPRESIÓN:
Pequeño nódulo pulmonar en el lóbulo inferior derecho.